TOMOGRAFÍA COMPUTADA DE TÓRAX

HALLAZGOS:
Vía aérea principal permeable. No se identifica condensaciones. Nódulo pulmonar sólido de 4 mm en el segmento apicoposterior del lóbulo superior izquierdo (imagen 82). Leve enfisema pulmonar paraseptal en lóbulos superiores y segmentos superiores de los lóbulos inferiores, en estos últimos segmentos asociado a mínimo vidrio esmerilado circundante. Superficies pleurales y pericardio sin alteraciones. Corazón de tamaño normal. Grandes vasos mediastínicos de trayecto de calibre normales. Ateromatosis calcificada de la torácica. Adenopatía retrocrural izquierda de 11 mm. Esqueleto torácico sin lesiones óseas traumáticas ni destructivas. En los segmentos visibles del abdomen se identifica gran masa sólida hepática derecha, la cual es heterogénea, mal delimitada, realza con el uso de medio de contraste y mide aproximadamente de 13 x 8 cm de diámetro, comprime el segmento intrahepático de la vena cava inferior. No se identifica la rama derecha de la vena porta. Nódulo suprarrenal izquierdo de 12 mm diámetro sólido, inespecífico.

IMPRESIÓN:
Adenopatía retrocrural izquierda. Nódulo pulmonar sólido en el lóbulo superior izquierdo, inespecífico. Enfisema pulmonar y algunos signos de enfermedad pulmonar relacionada a tabaco en lóbulos inferiores. Ateromatosis calcificada aórtica. Masa hepática de aspecto neoplásico. Nódulo suprarrenal izquierdo, indeterminado.